INFORME DE TC DE TÓRAX

DESCRIPCIÓN DE HALLAZGOS:
Persiste nódulo pulmonar en el segmento basal lateral del lóbulo inferior derecho, que ha aumentado de tamaño respecto a examen previo, actualmente mide 25 x 22 x 20 mm en sus ejes principales (previamente 18 x19 x17 mm en los mismos ejes). Amputación de bronquios subsegmentarios en relación con el nódulo. No se observa contacto con la pleura adyacente. Árbol traqueo-bronquial principal permeable. No se observa focos de condensación ni han aparecido otros nódulos. Mínimo enfisema paraseptal apical izquierdo. Opacidades reticulares y en vidrio esmerilado subpleurales periféricas bilaterales, de predominio basal, con aisladas bronquiolectasias por tracción. Superficies pleurales sin alteraciones. Pericardio fino. Corazón de tamaño normal Grandes vasos mediastínicos de trayecto y calibre conservados. Placas de ateroma aórticas parcialmente calcificadas. No se observa linfonodos mediastínicos aumentados de tamaño. No se observa lesiones óseas traumáticas ni infiltrativas. Pequeño nódulo tiroideo hipodenso en el lóbulo derecho Reservorio de quimioterapia sobre el musculo pectoral mayor derecho, con extremo distal de catéter en vena cava superior.

IMPRESIÓN DIAGNÓSTICA:
Nódulo pulmonar derecho de aspecto neoplásico, que ha aumentado de tamaño con respecto a examen previo. Signos de enfermedad pulmonar intersticial leve. Pequeño nódulo tiroideo derecho. Ateromatosis aórtica.